Tomografía computada de tórax
Hallazgos: Vía aérea principal permeable. Han aparecido focos de condensación que comprometen el segmento posterior del lóbulo superior derecho y prácticamente todos los segmentos del lóbulo inferior derecho, especialmente los basales. No se observa nódulos sospechosos. Atelectasia parcial del lóbulo medio. Moderado derrame pleural bilateral, algo mayor a izquierda. Grandes vasos del mediastino permeables y de calibre conservado. Calcificaciones parietales aórticas y en troncos supraaórticos. Corazón de tamaño normal. No se observa derrame pericárdico. Calcificaciones en arterias coronarias. Linfonodos mediastínicos paracardíacos derechos levemente aumentados de tamaño hasta 6 mm, los restantes grupos no superan los 10 mm. Sonda enteral con extremo distal en estómago. Esqueleto torácico sin lesiones infiltrativas.
Impresión: Hallazgos compatibles con neumonía multifocal derecha. Derrame pleural bilateral moderado. Ateromatosis aortocoronaria.